INFORME DE TC DE TÓRAX

DESCRIPCIÓN DE HALLAZGOS:
Árbol traqueo bronquial principal permeable. No observo imágenes de condensación. Engrosamiento intersticial intralobulillar subpleural bilateral de predominio basal asociado a extensas áreas de panalización y bronquiolectasias por tracción. Imágenes quísticas bilaterales ubicadas principalmente en zonas de mayor fibrosis pulmonar, la mayor de ellas en el LID, de 40 mm de diámetro. Nódulo sólido de 6 mm (imagen 89) ubicado en el segmento apical del lóbulo superior derecho. Nódulo de 7 mm paracardiaco anterior derecho, de naturaleza indeterminada. No se observa derrame pleural. Corazón de tamaño normal. Pericardio sin alteraciones. Grandes vasos mediastínicos de calibre y trayecto normales. Placas de ateroma calcificadas aórticas y de arterias coronarias. Linfonodos mediastínicos de tamaño normal. Hernia hiatal por deslizamiento. Cambios degenerativos de la columna dorsal.

IMPRESIÓN:
Enfermedad pulmonar intersticial difusa con elementos de fibrosis, consistente con UIP. Nódulos pulmonares derechos de naturaleza indeterminada. Hernia hiatal. Ateromatosis aórticas y de arterias coronarias.